Tomografía computada de tórax
Hallazgos: Tronco de arteria pulmonar de 26 mm, en límites normales. Se obtuvo adecuada opacificación de ramas principales e intra pulmonares, con lo que se demostró ausencia de tromboembolismo pulmonar. Aorta torácica no opacificada en este estudio, elongada, tortuosa y con calcificación leve del arco. Corazón de tamaño global conservado, sin dilatación de VD. Calcificación de arterias coronarias. Tráquea y bronquios principales permeables. Pulmones parcialmente insuflados, atelectasia subsegmentarias en ambos lóbulos inferiores. No observo foco de consolidación ni nódulos sospechosos. Pleura, pericardio sin hallazgos significativos. Tiroides aumentada de tamaño, de aspecto nodular y con calcificaciones.
Impresión: Examen negativo para tromboembolismo pulmonar. Ateromatosis aortocoronaria.